Informe de TC de tórax
Hallazgos: Tráquea y bronquios permeables, de calibre conservado. Parénquima pulmonar sin focos de condensación ni nódulos sospechosos. Banda cicatricial y granuloma calcificado en LID. Superficies pleurales normales, sin derrame. Grandes vasos del mediastino de trayecto y calibre conservado. Placas de ateroma calcificadas en la pared aórtica y arterias coronaria. Corazón aumentado de tamaño a expensas de las cavidades izquierdas. No se observan linfonodos hiliares o mediastínicos aumentados de tamaño. Esófago torácico de morfología y tamaño conservado. Grosor parietal normal. No se observan procesos expansivos en la pared del esófago o el mediastino. No se observa dilatación. Tiroides de estructura heterogénea, con un nódulo en el lado izquierdo de 13 mm. No se identifican lesiones óseas.
Impresión: Examen sin hallazgos sospechosos de lesión parietal esofágica o mediastínica. Cardiomegalia. Aterosclerosis aórtica y coronaria. Nódulo tiroideo izquierdo.